Informe de TC de tórax
Hallazgos: Árbol traqueo-bronquial principal permeable. Pulmones sin imágenes de condensación. Enfisema leve, de distribución preferente centrolobulillar en ambos lóbulos superiores, y predominio en segmentos apicales. Se observan pequeños nódulos pulomanes sólidos, los de mayor tamaño en el segmento lateral del LID de 4 mm de diámetro (imagen 78) y en el segmento anterior del LSD (imagen 41) del mismo tamaño. Atelectasias subsegmentasias pasivas en segmentos medial del LM y en la língula. Superficies pleurales y pericardio sin alteraciones. Silueta cardíaca aumentada de tamaño. Grandes vasos mediastínicos de trayecto y calibre normales. Extensa ateromatosis de la aorta torácica y abdomina. No se observan linfonodos mediastínicos aumentados de tamaño. Esqueleto torácico sin lesiones traumáticas ni infiltrativas evidentes. Osteofitos prominentes en la columna dorsal baja. En imágenes de abdomen superior se observa parcialmente una lesión de baja densidad bien delimitada de 6 cm de diámetro que pudiese corresponder a quiste renal derecho descrito en tomografía de abdomen del 09.12.2013.
Impresión: Leve enfisema centrolobulillar. Ateromatosis aórtica. Lesión quística, probablemente de origen renal derecha.